TC de tórax

Hallazgos:
Examen técnicamente muy limitado, con artefacto de movimiento y parcial opacificación de arterias pulmonares distales. No se identifican defectos de llene evidentes en arterias pulmonares. Tronco de la arteria pulmonar de 26 mm de diámetro. Cámaras cardiacas de tamaño conservado, con relación VD/VI menor a 1. Superficie pericárdica sin alteraciones. Grandes vasos mediastínicos sin alteraciones. Adenopatías hiliares y mediastinínicas, de hasta 26 mm subcarinal. No se observa derrame pleural. Árbol traqueo-bronquial principal permeable. Múltiples opacidades periféricas, algunas nodulares, rodeadas de vidrio esmerilado en todo los lóbulos pulmonares, con algunos focos de condensación y bandas parenquimatosas. En el esqueleto torácico no se observan lesiones óseas destructivas. Cambios degenerativos dorsales. Hígado de tamaño normal, bordes nodulares y amplitud de cisuras. Bazo aumentado tamaño mide hasta 180 mm. Vesícula no distendida, con colelitiasis.

Impresión:
Examen sin evidencias categóricas de tromboembolismo pulmonar. Los hallazgos descritos en parénquima pulmonar, son sugerentes de neumopatía multifocal. El diagnóstico diferencial lo incluyen gérmenes atípicos y menos frecuentemente otros vasculopatías. Adenopatías hiliares y mediastínicas, posiblemente reactivas. Signos de daño hepático, asociado a esplenomegalia. Colelitiasis.